TC DE TÓRAX
DESCRIPCIÓN DE HALLAZGOS: Examen técnicamente adecuado, con buena opacificación de la arteria pulmonar y sus ramas. Defecto de llene subsegmentario en el segmento posterior del LID. Dilatación del tronco de la arteria pulmonar, mide 31 mm. Resto de los grandes vasos mediastínicos de calibre conservado. Dilatación del VD, con relación VD/VI<1. Árbol traqueo-bronquial principal permeable. Tubo traqueal adyacente a la carina. Focos de condensación de distribución periférica, de menor extensión y densidad en ambas bases. Las opacidades en vidrio esmerilado son más extensas y se observa un foco de relleno alveolar apical derecho que no estaba presente previamente. Superficies pleurales y pericardio sin alteraciones. No se observan linfonodos mediastínicos aumentados de tamaño.
IMPRESIÓN DIAGNÓSTICA: Signos de tromboembolismo pulmonar subsegmentario. Leve dilatación de la arteria pulmonar. Disminución de la densidad y extensión de focos de condensación. Mayor vidrio esmerilado y foco de relleno alveolar apical derecho no presente previamente.